Informe de TC de tórax
Descripción de hallazgos: Tráquea y bronquios principales permeables. Leve engrosamiento parietal en los bronquios segmentarios. Grandes vasos mediastínicos de trayecto y calibre normales. Aun es visible el patrón de atenuación en mosaico de predominio basal que asocia aumento del calibre de los vasos pulmonares en las zonas con presencia de vidrio esmerilado. No se observa imágenes de condensación. Aumento significativo del tamaño del nódulo sólido subpleural del segmento apical del lóbulo superior derecho, actualmente mide 7 mm vs 3 mm en el estudio previo (imagen 70). No han aparecido otros nódulos. No se observa derrame pleural. Corazón de tamaño normal. Leve derrame pericárdico , que no ha variado significativamente respecto a estudio previo, aun presenta un grosor máximo de 7 mm. No se observan linfonodos mediastínicos mayores de 10 mm. Esqueleto torácico sin lesiones de aspecto infiltrativo ni traumáticas. Resto sin cambios.
Impresión: Significativo aumento del tamaño del nódulo pulmonar solido del lóbulo superior derecho, en el contexto de progresión de la enfermedad de base. Resto sin cambios.